TOMOGRAFÍA COMPUTADA DE TÓRAX

DESCRIPCIÓN DE HALLAZGOS:
Insuflación pulmonar adecuada. Nódulo de 2 mm de diámetro en el segmento basal lateral del lóbulo inferior derecho. Nódulo de 2 mm de diámetro en el segmento basal anterior del lóbulo inferior derecho. El árbol traqueobronquial principal se observa permeable. Las estructuras vasculares mediastínicas no presentan alteraciones. Cámaras cardiacas de tamaño normal. No se observa lesión ósea.

IMPRESIÓN DIAGNÓSTICA:
Pequeños nódulos pulmonares de naturaleza indeterminada en el lóbulo inferior derecho.